Hallazgos:
Tráquea y bronquios principales permeables. Campos pulmonares adecuadamente insuflados, sin imágenes de condensación, masas ni nódulos, tampoco hay signos de enfermedad intersticial. Nódulo densamente calcificado de 2 mm en el lóbulo superior derecho. No se observa derrame pleural. No se observa adenopatías mediastínicas. Esófago torácico sin alteraciones tomográficas. Aorta y arteria pulmonar de calibre normal.

Impresión diagnóstica:
Sin hallazgos de carácter patológico.